Tomografía computada de tórax
Descripción de hallazgos: Árbol traqueo-bronquial principal permeable. Persiste la disminución de volumen del segmento apical del lóbulo superior derecho, asociado a bandas cicatriciales, pequeños nódulos calcificados y a bronquiectasias por tracción, sin cambios. Bandas cicatriciales apicales izquierdas, también sin cambios. Nódulo sólido de 5 mm (imagen 174) en segmento superior de lóbulo inferior derecho, sin cambios. No se identifica otros nódulos mayores a 4 mm. No se observa focos de condensación. Atelectasias subsegmentarias bibasales. Áreas aisladas de enfisema centrolobulillar bilaterales. Patrón de atenuación en mosaico pulmonar bilateral, con menor número de estructuras vasculares en las áreas hipodensas. No se visualiza engrosamiento ni derrame pleural. Tampoco hay neumotórax. Corazón aumentado de tamaño a expensas de ambas aurículas. No se observa engrosamiento ni derrame pericárdico. Grandes vasos mediastínicos de trayecto y calibre conservados. Escasas placas calcificadas aortocoronarias y en el plano valvular aórtico. No se observa adenopatías hiliares ni mediastínicas. Fracturas costales del 8vo al 10º arcos costales izquierdos, con signos de consolidación en evolución Y secuela de fractura del 11º arco costal posterior izquierdo. Herniación de tejido adiposo en defectos diafragmáticos posteriores bilaterales, mayor a izquierda, sin cambios.
Impresión diagnóstica: Pequeño nódulo pulmonar derecho, sin cambios respecto controles previos. Cicatrices apicales bilaterales. Signos de bronquiolitis constrictiva. Escaso enfisema pulmonar. Cardiomegalia. Ateromatosis calcificada aortocoronaria. Hernias de Bochdalek bilaterales.